Descripción de hallazgos:
Examen técnicamente adecuado, con buena opacificación de la arteria pulmonar y sus ramas. Defectos de llene compatibles con trombos en ramas para el segmento posterior del lóbulo superior derecho y apicoposterior del lóbulo superior izquierdo. Tronco de la arteria pulmonar de 37 mm de diámetro. La aorta ascendente mide 32 mm de diámetro. Cámaras cardiacas de tamaño conservado, con relación VD/VI < 1. No se observan linfonodos mediastínicos aumentados de tamaño. Superficies pleurales y pericardio sin alteraciones. Árbol traqueo-bronquial principal permeable. Pulmones poco insuflados. Focos de condensación parcheados, algunos con patrón perilobulillar, de predominio periférico y basal asociados a áreas de vidrio esmerilado. Esqueleto torácico sin lesiones.

Impresión:
Examen negativo para tromboembolismo pulmonar. Signos de hipertensión pulmonar. Neumonía multifocal extensa con algunos elementos de organización, en patrón típico de COVID 19.